Tomografía computada de tórax
Descripción de hallazgos: Vía aérea principal permeable. No se observa focos de condensación. Patrón intersticial pulmonar bilateral caracterizado por engrosamiento septal y opacidades reticulares de distribución periférica y predominio basal, con presencia bronquiolectasias por tracción y tenue vidrio esmerilado. No se observa panalización. No se identifica nódulos pulmonares sospechosos. Aumento de calibre del tronco arteria pulmonar hasta 32 mm. Aorta torácica de calibre conservado, con calcificaciones parietales, así como en los troncos supraaórticos. Corazón de tamaño conservado. Calcificaciones extensas en el trayecto de las arterias coronarias. No se observa linfonodos mediastínicos mayores de 10 mm. No se identifica derrame pleural. Esqueleto torácico sin lesiones destructivas. Hígado de contornos nodulares y bordes romos. El bazo es de tamaño normal. Divertículos sin signos de complicación en las porciones visibles del colon,
Impresión: Enfermedad pulmonar difusa con fibrosis, con patrón de posible UIP. Dilatación del tronco arterial pulmonar. Ateromatosis aortocoronaria. Signos tomográficos de daño hepático crónico.